Hallazgos:
Árbol traqueo-bronquial principal permeable. No se observa imágenes de condensación. Los nódulos sólidos y subsólidos de lóbulos superiores actualmente son casi imperceptibles y probablemente se trataban de tapones mucosos. Estabilidad de los múltiples nódulos sólidos bilaterales de predominio subpleural, los cuales mantienen similares características respecto a estudios previos. Enfisema centroacinar estable. Superficies pleurales y pericardio sin alteraciones. Corazón de tamaño normal. Calcificaciones coronarias. Grandes vasos mediastínicos de trayecto y calibre normales. Ateromatosis aórtica y de vasos supraaórticos. Tronco de la arteria pulmonar de 27 mm. No se observan linfonodos mediastínicos aumentados de tamaño. Esqueleto torácico sin lesiones de aspecto agresivo. Cambios degenerativos mutisegmentarios.

Impresión:
Resolución de los pequeños nódulos sólidos y subsólidos de lóbulos superiores, algunos de ellos posiblemente correspondían a tapones mucosos y otros de origen inflamatorio-infeccioso. Estabilidad de los restantes múltiples nódulos pulmonares conocidos. Enfisema pulmonar centroacinar estable. Resto sin cambios significativos que consignar.